TC de tórax
Descripción de hallazgos: Árbol tráqueo-bronquial principal permeable. Pulmones sin imágenes de condensación ni nódulos. No se observa derrame pleural. No se observa linfonodos mediastínicos aumentados de tamaño. Corazón de tamaño normal. Grandes vasos mediastínicos de trayecto y calibre normal. El estudio con ventana ósea no evidencia lesiones del esqueleto torácico.
Impresión: Examen sin hallazgos de significado patológico.